Informe de TC de tórax
Descripción de hallazgos: Se logra adecuado contraste a nivel de arteria pulmonar y ramas segmentarias. No se observan defectos de llene sugerentes de trombos. Arteria pulmonar a nivel de la bifurcación de calibre normal. Cámaras cardiacas de tamaño normal, sin desviación de septo y con relación VD/VI menor a 1. Árbol tráqueo-bronquial principal permeable. Grandes vasos mediastínicos de trayecto y calibre normal. Pulmones bien insuflados. En el lóbulo superior izquierdo se observan dos nódulos sólidos de hasta 5mm. En el lóbulo medio y en el lóbulo inferior izquierdo se observan nódulos calcificados de 5mm. Bandas atelectásicas en los lóbulos superior e inferior izquierdos No se observa derrame pleural. No se observa linfonodos mediastínicos aumentados de tamaño. Linfonodo calcificado hiliar izquierdo.
Impresión diagnóstica: Examen negativo para tromboembolismo pulmonar. Nódulos pulmonares de naturaleza indeterminada.